TC de tórax

Hallazgos:
Traquea y bronquios principales permeables y de calibre conservado. En el lóbulo superior derecho se observa una opacidad nodular de aspecto residual. Nódulo de 5 mm. en el segmento anteromedial del lóbulo inferior izquierdo, no calcificado. No se observan focos de condensación. Neumotórax marginal izquierdo. En ambos apices pulmonares se observan pequeñas márgenes aéreas quísticas subpleurales, que corresponden a bulas o blebs no mayores de 1 cm. No se observa derrame pleural. Grandes vasos de configuración y calibre conservado. Corazón de tamaño normal. No se observa linfonodos hiliares o mediastínicos aumentados de tamaño. Discreto enfisema subcutáneo izquierdo.

Impresión:
Pequeñas bulas apicales bilaterales. Neumotórax marginal izquierdo. Nódulo pulmonar izquierdo aislado que probablemente corresponde sólo a un granuloma